INFORME DE TC DE TÓRAX

DESCRIPCIÓN DE HALLAZGOS:
Árbol traqueobronquial principal permeable. No se observan imágenes de condensación. Han desaparecido las opacidades nodulares centrolobulillares en el pulmón derecho, descritas en estudio previo. Pequeña opacidad peribronquiolar del segmento superior del lóbulo inferior izquierdo, persiste sin cambios (imagen 124). No se observa otros nódulos sospechosos. Superficies pleurales y pericardio sin alteraciones. Silueta cardíaca tamaño normal. Grandes vasos mediastínicos de calibre trayecto normales. Algunas placas calcificadas en el arco aórtico y vasos supraaórticos. No se observan linfonodos mediastínicos ni hiliares aumentadas de tamaño. El linfonodo paraaórtico derecho descrito en estudio previo ha disminuido tamaño, actualmente mide 4 mm. No se identifican lesiones óseas traumáticas ni destructivas. Espondilosis dorsal. Nódulos tiroideos hipodensos, sin variación. Reservorio de quimioterapia en región pectoral derecha, con extremo distal en la aurícula derecha.

IMPRESIÓN DIAGNÓSTICA:
Examen sin evidencia de diseminación.